Informe de TC de tórax

Descripción de hallazgos:
Árbol tráqueo-bronquial principal permeable. Disminución de volumen del lobulo medio y lóbulo inferior derecho. Ambos presentan bronquiectasias cilíndricas y varicosas en todos sus segmentos. En el lobulo inferior derecho se observa areas hipertransparente y con escasos elementos vasculares, posiblemente por bronquiolitis constrictiva asociada a las bronquiectasias. Banda parenquimatosa de aspecto cicatricial en ápice del LSD. Grandes vasos mediastínicos de trayecto y calibre normal. Placas calcificadas en las paredes aorticas y arterias coronarias. No se observa derrame pleural. Cisura pleural accesoria a izquierda. No se observa linfonodos mediastínicos aumentados de tamaño. Corazón de tamaño normal.

Impresión diagnóstica:
Sin signos de EPID. Bronquiectasias en lobulo medio e inferior derecho. Ateromatosis calcica aortica y coronaria.